Informe de TC de tórax
Hallazgos: Tráquea y bronquios principales permeables. Las dos lesiones irregulares de contornos mal definidos en el segmento superior del lobulo inferior izquierdo no han variado, miden aproximadamente 6 mm de diámetro. Persiste una opacidad nodular de base pleural en el segmento basal medial del lóbulo inferior derecho, actualmente mide 0,9 cm de diámetro. Opacidad triangular de base pleural en el lóbulo superior derecho, de 8 mm de diámetro, sin variaciones. Septos interlobulillares engrosados en las bases pulmonares, sin variaciones. Linfonodos mediastínicos paratraqueales de 8 a 9 mm de diámetro en el eje menor, sin cambios. Ambos troncos venosos braquiocefálicos filiformes y sin flujo. El catéter de quimioterapia tiene su extremo distal en el tronco venoso braquiocefálico izquierdo. Abundante circulación colateral a través de la cual llega el medio de contraste al sistema venoso acigos. Corazón de tamaño normal. Leve derrame pericardico.
Impresión diagnóstica: Disminución de tamaño de nódulo periférico del en el lóbulo inferior derecho. Resto de las lesiones pulmonares estables, no se demostró nuevas lesiones. Secuelas de trombosis de los troncos venosos braquiocefálicos.